Informe de TC de tórax
Hallazgos: Vía aérea principal permeable. No se observa focos de condensación. Moderado enfisema pulmonar de predominio paraseptal. Destaca un foco de enfisema paraseptal en el segmento apical del lóbulo superior derecho de límites mal definidos y pared gruesa. Opacidades en vidrio esmerilado peribroncovasculares y periféricas en el segmento posterior del lóbulo superior derecho y de los lóbulos inferiores, mayor a izquierda. No se observan nódulos pulmonares sospechosos ni derrame pleural. Grandes vasos mediastínicos permeables y de calibre normal, con extensas placas de ateroma hipodensas y de superficie irregular aórticas y en troncos supraaórticos, especialmente en aorta descendente y origen de arteria subclavia izquierda. Corazón de tamaño normal. Tejido con densidad de partes blandas en el mediastino, a nivel paratraqueal derecho de aproximadamente de 19 x 24 mm, que en se extienden hacia caudal, sin identificarse un plano de clivaje con la pared lateral derecha de la tráquea ni con el bronquio fuente derecho, que presenta engrosamiento parietal, con disminución de calibre de su lumen, así como el bronquio lobar superior derecho. También contacta la superficie de los troncos supraaórticos, que se encuentran permeables y de calibre normal. Linfonodo paratraqueal inferior izquierdo de 13 mm en el eje menor. Linfonodos cervicales inferiores de hasta 18 mm en el eje mayor a derecha. Focos nodulares escleróticos en esternón y cuerpos vertebrales, el mayor en T11.
Impresión: Tejido de partes blandas en mediastino derecho con extensión a la pared de la vía aérea según lo descrito que puede ser de origen neoplásico. Adenopatías paratraqueal inferior izquierda y cervicales inferiores. Enfisema pulmonar. Opacidad pulmonar focal en relación enfisema en el lóbulo superior derecho de naturaleza indeterminada. Se sugiere controlar. Vidrio esmerilado bilateral, que puede ser de origen inflamatorio. Ateromatosis aórtica y de troncos supraaórticos, con placas de aspecto vulnerable el arco aórtico y aorta descendente. Imágenes escleróticas en esqueleto torácico, pueden corresponder a focos de enostosis o a lesiones secundarias osteoblásticas.